TC de tórax
Hallazgos: Traqueostomía bien situada. Tráquea y bronquios principales permeables, sin signos de rotura traqueal evidente. Atelectasia parcial del lóbulo superior izquierdo y de ambos lóbulos inferiores. Mínimo neumotórax derecho, con tubo pleural derecho sin acodaduras, con su extremo distal hacia anterior. Moderado neumotórax izquierdo. Neumomediastino, neumopericardio, neumoperitoneo y enfisema de las partes blandas del cuello y del hemitórax derecho. Corazón de tamaño normal. Sin derrame pericárdico. Grandes vasos mediastínicos de trayecto normal. Tronco de la arteria pulmonar mide 27 mm de diámetro. Catéter venoso central subclavio derecho con extremo distal insinuado en la vena cava superior. Linfonodos mediastínicos de tamaño normal. Esqueleto torácico sin lesiones.
Impresión diagnóstica: Moderado neumotórax a izquierda y mínimo a derecha, con atelectasia parcial de ambos lóbulos inferiores y del lóbulo superior izquierdo. Neumomediastino, neumopericardio, neumoperitoneo y enfisema de partes blandas cervicales y torácicas, de causa no evidente.